TC de tórax

Hallazgos:
Examen técnicamente adecuado, con buena opacificación de la arteria pulmonar y sus ramas. No se observan defectos de llene en el árbol arterial pulmonar compatibles con trombos. Tronco de la arteria pulmonar de 26 mm de diámetro. Cámaras cardiacas de tamaño conservado, con relación VD/VI < 1. Grandes vasos mediastínicos sin alteraciones. Ateromatosis aórtica y coronaria calcificada. Adenopatías subcarnales de hasta 12 mm. No se identifica derrame pleural. Pericardio sin alter Pulmones hipoinsuflados. Vía aérea central permeable. Cambios postquirúrgicos de lobectomía media. Extensas opacidades pulmonares bilaterales en vidrio esmerilado de predominio periférico y en los lóbulos inferiores, han aumentado de amplitud, de distribución y densidad respecto estudio previo. Algunas de ellas asemejan la apariencia de una neumonía organizada. Los nódulos sólidos del segmento apicoposterior del LSI , del segmento anterior del LSI y del segmento basal posterior son de similar tamaño que estudio previo. No han aparecido nuevos nódulos pulmonares mayores de 5 mm de diámetro. No se observa lesiones óseas destructivas traumáticas evidentes. Pequeña hernia hiatal por deslizamiento sin cambios.

Impresión diagnóstica:
Examen sin evidencia de tromboembolismo pulmonar. Neumonía multifocal sugerente de CoVID 19 ha aumentado de extensión densidad respecto estudio previo, actualmente de compromete todo los lóbulos pulmonares y posee signos de organización. Nódulos pulmonares, sin cambios respecto estudio previo. Ateromatosis aortocoronaria. Adenopatía subcarinal sin cambios.